TOMOGRAFÍA COMPUTADA DE TÓRAX

HALLAZGOS:
Árbol traqueo-bronquial principal permeable. No se observan imágenes de condensación. Nódulo pulmonar subpleural en segmento posterior de LSD de 3 mm (Img 63). Dos nódulos sólidos en segmento superior de LID de 3 mm. (Img 93 y 96). No se identifican otros nódulos. No se observa derrame pleural. Pericardio sin alteraciones. Corazón de tamaño normal. Grandes vasos mediastínicos de calibre y trayecto normales. No se observan linfonodos mediastínicos aumentados de tamaño. Esqueleto torácico sin lesiones óseas de aspecto agresivo.

IMPRESIÓN:
Pequeños nódulos pulmonares de naturaleza indeterminada.